Tomografía computada de tórax
Hallazgos: Examen técnicamente adecuado, con buena opacificación de la arteria pulmonar y sus ramas. No se observan defectos de llene endovasculares en el árbol arterial pulmonar compatibles con trombos. Tronco de la arteria pulmonar de 30 mm de diámetro. Relación VD/VI < 1. Ambos valores en rango normal. Resto de los grandes vasos mediastínicos de calibre normal. Placas de ateroma calcificadas en aorta, ramas supraaórticas y arterias coronarias. Corazón de tamaño normal. Moderado derrame pericárdico. Leve aumento de atenuación del tejido adiposos mediastínico. Se identifican múltiples adenopatías paratraqueales superiores e inferiores bilaterales, paraaórticas, subaórticas, subcarinales, hiliares, retrocrurales, cervicales inferiores y supraclaviculares, algunas de centro necrótico y que miden hasta 23mm. Derrame pleural bilateral, moderado a derecha y leve izquierda. Se visualizan múltiples placas pleurales bilaterales, de superficie irregular y con calcificaciones, tanto en el aspecto anterior como posterior de la pleura parietal. Árbol traqueo-bronquial principal permeable. Pulmones hipoinsuflados. Engrosamiento septal y del intersticial axial del lóbulo superior derecho. Atelectasia parcial del lóbulo inferior derecho. Adenopatías retroperitoneales, en ligamento gastrohepático y gastroduodenal, que miden hasta 16 mm. Múltiples lesiones focales hepáticas hipodensas. En el cuerpo del páncreas de identifica una lesión hipodensa con calcificaciones periféricas, que mide 17 mm.
Impresión: Examen sin evidencias de tromboembolismo pulmonar. Múltiples adenopatías mediastínicas, hiliares, cervicales, retroperitoneales, gastrohepáticas y gastroduodenales, algunas de centro necrótico. Engrosamiento del intersticio axial y periferico en lóbulo superior derecho ¿linfangitis carcinomatosa? Moderado derrame pericárdico. Placas pleurales calcificadas bilaterales. Pueden corresponder a enfermedad pleural por exposición a asbesto. Moderado derrame pleural bilateral.